Tomografía computada de tórax

Hallazgos:
Árbol traqueo-bronquial principal permeable. Discreto engrosamiento parietal bronquial. No se observan imágenes de condensación ni nódulos sospechosos. Pequeño nódulo de 3 mm en el segmento apicoposterior de lóbulo superior izquierdo, sin significado patológico. Superficies pleurales sin alteraciones. No se observa derrame pleural Corazón de tamaño normal. Calcificaciones de vasos coronarios. No se observa derrame pericárdico. Grandes vasos mediastínicos de trayecto y calibre normales. No se identifica nódulos o masas en el mediastino anterior, tampoco tejido tímico. No se observan linfonodos mediastínicos ni hiliares aumentados de tamaño. Esqueleto torácico sin lesiones de aspecto agresivo. Lesión focal hepática hipodensa adyacente al lecho vesicular, posiblemente quiste.

Impresión diagnóstica:
Ateromatosis coronaria.